Tomografía computada de tórax

Hallazgos:
Tráquea y vía área central permeable de calibre normal. Compromiso micronodular pulmonar caracterizado por pequeñas opacidades centrolobulillares, algunas de ellas ramificadas en ambos lóbulos superiores, que no estaban presentes en el estudio previo; así también se observan algunos nódulos de mayor tamaño, tales como un nódulo de 4 mm en segmento apicoposterior de lóbulo superior izquierdo y otro de 6 mm en el segmento anterior del lóbulo superior derecho, cabe consignar que estas opacidades nodulares no estaban presentes en el estudio previo. Con respecto al estudio que se comenta, ya no son visibles las opacidades difusas en vidrio esmerilado. Ha aparecido derrame pleural derecho de leve cuantía. Derrame pericárdico. Corazón y grandes vasos de calibre y trayecto normal. Adenopatías paracardíacas derechas de hasta 10 mm. no evidente en estudio previo. No observo lesiones óseas.

Impresión:
Compromiso micronodular en lóbulos superiores, que en contexto de este paciente da como primera posibilidad microembolias tumorales arteriolares, diagnóstico diferencial con bronquiolitis infecciosa. Nódulos de reciente aparición en ambos lóbulos superiores sugerentes de implantes hematógenos. Derrame pleural derecho. Derrame pericárdico. Pequeñas adenopatías paracardíacas.